TC de tórax

Descripción de hallazgos:
Árbol traqueo-bronquial principal permeable. Extensas opacidades en vidrio esmerilado bilaterales, periféricas y de predominio en lóbulos inferiores. Nódulos subsólidos con componente sólido de hasta 7 mm parcialmente calcificados en el lóbulo superior derecho y uno en la língula, indeterminados. Superficies pleurales y pericardio sin alteraciones. Grandes vasos mediastínicos de calibre y trayecto conservado. Placas de ateroma calcificadas en arco aórtico. Corazón de tamaño normal. Ateromatosis cálcica de la arteria coronaria derecha. No se observa linfonodos mayores de 10 mm. Esqueleto torácico sin lesiones óseas traumáticas ni destructivas. Quiste renales a derecha.

Impresión:
Extensas opacidades difusas en vidrio esmerilado bilaterales patrón típico de neumonia COVID 19. Nódulos sólidos en ambos lóbulos superiores, parcialmente calcificados, que se sugiere controlar posterior a cuadro agudo. Ateromatosis aortocoronaria. Quiste renal derecho.